TC de tórax
Descripción de hallazgos: Examen técnicamente adecuado, con buena opacificación de la arteria pulmonar y sus ramas hasta el nivel segmentario, las que demuestran calibre normal, contornos regulares, sin evidencias categóricas de tromboembolismo. El tronco de arteria pulmonar mide 23 mm de diámetro. Cámaras cardíacas de tamaño conservado con relación VD/VI <1. Grandes vasos mediastínicos sin alteraciones. No se observan adenopatías mediastínicas. Superficies pleurales y pericardio sin alteraciones. Árbol traqueo-bronquial principal permeable. Pulmones adecuadamente insuflados, con opacidades en vidrio esmerilado de distribución parcheada, predominantemente subpleurales en el lóbulo inferior derecho. No se observa derrame pleural. Pequeña hernia hiatal.
Impresión: Examen sin evidencias categóricas de tromboembolismo pulmonar. Opacidades en vidrio esmerilado periféricas en el lóbulo inferior derecho de probable origen inflamatorio / infeccioso.